TC DE TÓRAX
HALLAZGOS: Árbol traqueo-bronquial principal permeable. Moderado enfisema pulmonar de distribución preferente paraseptal, bullas subpleurales en ambos vértices. Cicatriz pulmonar con material de sutura en el vértice izquierdo. Opacidad plana de aspecto benigno en lóbulo inferior derecho (imagen 198). Nódulo pulmonar sólido subpleural de forma triangular en el lóbulo inferior derecho mide 4 mm (imagen 222), con características de linfonodo. No se evidencia neumotórax. Superficies pleurales sin alteraciones. No se observa derrame pleural. Pericardio fino. Silueta cardíaca de tamaño normal. Dos stent en la arteria coronaria derecha. Grandes vasos mediastínicos de trayecto y calibre conservados. Ateromatosis calcificada a nivel del arco aórtico. No se observa linfonodos mediastínicos aumentados de tamaño. Esqueleto torácico sin lesiones traumáticas ni infiltrativas.
IMPRESIÓN: Nódulo con características de linfonodo en el lóbulo inferior derecho, como medida de seguridad se sugiere controlar con tomografía en tres meses. Enfisema pulmonar. Ateromatosis aórtica y coronaria.